TC de tórax

Hallazgos:
Tráquea y bronquios de calibre normal, permeables. Lesiones nodulares pulmonares bilaterales periféricos, de hasta 7 mm la mayor ubicada en lóbulo inferior izquierdo siendo previamente de 4 mm. No se observa derrame pleural. Corazón de tamaño y configuración normales. Arteria pulmonar de calibre normal. Aorta de calibre y trayecto normales. Cava superior y tronco vasculares supraaórticos calibres conservados. Catéter de quimioterapia yugular derecho con extremo distal en vena cava superior. No se han agregado adenopatías mediastínicas. Persisten linfonodos periesofágicos de 3 mm y paraaórtico de 4 mm, sin cambios. No se han agregado lesiones óseas.

Impresión:
Control Ca de colon. Leve incremento de tamaño de múltiples nódulos pulmonares respecto del estudio previo, probablemente secundarios. Resto sin variación.